TC de tórax
Descripción de hallazgos: Árbol tráqueo-bronquial principal permeable. Condensación de distribución peribroncovascular en el lóbulo superior izquierdo, con estructuras bronquiales dilatadas en su espesor y componente atelectásico. En el lóbulo superior derecho se observa tambien algunos pequeños focos de condensación de distribución peribroncovascular. Areas de atenuación en vidrio esmerilado en ambos pulmones. Áreas de relleno alveolar perifericas en segmentos basales de ambos lóbulos inferiores y en segmento lingular inferior, asociado a discretas áreas en vidrio esmerilado y bronquiloectasias por tracción. No se observa panalización. No se observa derrame pleural. Engrosamiento pleural nodular adyacente al domo diafragmático izquierdo de 14 mm, asociado a calcificación nodular gruesa en su interior. No se observa linfonodos mediastínicos aumentados de tamaño. La aorta ascendente mide 42 mm y el tronco de la arteria pulmonar 28 mm. Placas de ateroma calcificadas del arco aórtico, aorta descendente y en arterias coronarias. Corazón aumentado de tamaño. Desfribilador automático implantable con cables contínuos, y extremos distales en aurícula y ventrículo derecho. Moderada dilatación de la vía biliar extrahepática, mide 13 mm, sin un factor obstructivo evidente. Lesión hipodensa redondeada de 16 mm y -13 UH de atenuación en la cola pancreática. Lesión nodular hipondesa de 0 UH en el polo superior del riñón izquierdo.
Impresión: Imágenes de relleno alveolar multisegmentarias de distribución peribroncovascular que pueden corresponder a focos de neumonia organizada asociado a areas de atenuación en vidrio esmerilado ¿toxicidad por Amiodarona? Leve dilatación de la aorta ascendente. Aumento de tamaño cardíaco. Ateromoatosis cálcica aórtica y coronaria.